TC de tórax

Hallazgos:
Árbol traqueobronquial principal permeable. No se observan imágenes de condensación. Pequeño nódulo pulmonar subsólido de 4 mm en segmento basal anterolateral izquierdo (imagen 258). No se observan otros nódulos mayores de 3 mm. Superficie pleural y pericardio sin alteraciones. Distancia mínima del pericardio a superficie posterior del esternón de 11 mm. Grandes vasos mediastínicos de calibre y trayecto conservados. Aorta ascendente de 33 mm de diámetro máximo. Pequeña placa calcificada marginal en el arco aórtico y en el origen de la arteria carótida común derecha. Tronco de la arteria pulmonar 25 mm Corazón de tamaño normal. Calcificaciones en DA y ramas diagonales, así como también en circunfleja y coronaria derecha. Linfonodos mediastínicos de tamaño normal. Esqueleto torácico sin evidencia de lesión traumática ni infiltrativa. Cambios degenerativos en columna dorsal. Nódulo tiroideo derecho de 14 mm. Contenido espontáneamente denso en porción declive vesicular, que puede corresponder a barro biliar y/o microlitiasis.

Impresión diagnóstica:
Pequeño nódulo pulmonar subsólido basal izquierdo, inespecífico. Enfermedad ateromatosa de arterias coronarias. Leve ateromatosis aórtica y en origen de la AC común derecha. Nódulo tiroideo derecho.